TC de tórax
Hallazgos: Árbol traqueo branquial permeable, con engrosamiento bronquial difuso. Leve dilatación bronquial cilíndrica bibasal. Pequeños nódulos pulmonares bilaterales de hasta 4 mm. No se observa nódulos de morfología sospechosa. No se observan focos de condensación. Enfisema paraseptal leve. Superficies pleurales y mediastino sin alteraciones. Grandes vasos mediastínicos de tamaño conservado. Corazón de tamaño normal. Ateromatosis coronaria. No se observa linfonodos mediastínicos aumentados de tamaño. Adenopatías de hasta 10 mm en el hilio hepático. No se observan lesiones óseas destructivas en el esqueleto torácico. Espondilosis dorsal. Lesión de estirpe lipomatosa intramuscular de 7 mm en musculatura escapular derecha, posiblemente lipoma. Pequeño nódulo hipodenso subcutáneo superficial en la región axilar derecha de aspecto quístico. Calcificación puntiforme en el lóbulo tiroideo derecho.
Impresión: Enfisema pulmonar leve. Ateromatosis coronaria. Adenopatías en el hilio hepático.